TOMOGRAFÍA COMPUTADA DE TÓRAX

DESCRIPCIÓN DE HALLAZGOS:
Examen limitado parcialmente por artefacto de movimiento e hipoinsuflación pulmonar. Árbol traqueobronquial principal permeable, con engrosamiento bronquial difuso. Extensas opacidad se envía esmerilado difuso bilateral, asociado a engrosamiento liso de los septos y de las cisuras, de aspecto congestivo. No se evidencian focos de condensación en este estudio no contrastado. Derrame pleural bilateral moderado, asociado a atelectasias parciales de ambos lóbulos inferiores y subsegmentarias del aspecto posterior de la língula, lóbulo medio y ambos lóbulos superiores. Pericardio sin alteraciones. Corazón de tamaño aumentado. Calcificaciones en vasos coronarios. Grandes vasos mediastínicos de trayecto conservado. Leve dilatación de aorta ascendente, mide 42mm. Placas de ateroma calcificadas en paredes de aorta y vasos supraórticos. Adenopatías paratraqueales inferiores hasta 12mm. No se identifican lesiones infiltrativas en esqueleto torácico. Marcapaso en región pectoral izquierda con electrodos situados en atrio y ventrículo derechos.

IMPRESIÓN:
Signos de edema pulmonar agudo. Derrame pleural bilateral moderado, asociado a atelectasias bilaterales. Ateromatosis aortocoronaria y de vasos supraórticos.